Descripción de hallazgos:
Árbol traqueo-bronquial principal permeable. Nódulo de 4 mm en LID segmento superior (Imagen 154). Superficies pleurales y pericardio sin alteraciones. Corazón de tamaño normal. Grandes vasos mediastínicos de trayecto y calibre normales. No se observa linfonodos mediastínicos aumentados de tamaño. Esqueleto torácico sin lesiones traumáticas ni infiltrativas evidentes. Bocio mayor en lóbulo derecho, con nódulos hipodensos bilaterales.

Impresión:
Pequeño nódulo pulmonar en LID, de naturaleza indeterminada. Bocio nodular.